TC DE TÓRAX

HALLAZGOS:
Árbol tráqueo-bronquial principal permeable. Grandes vasos mediastínicos de trayecto y calibre normal. Calcificaciones parietales aorticas y coronarias. Pulmones bien insuflados, sin imágenes de condensación. Dos nódulos calcificados en segmento apicoposterior del lóbulo superior izquierdo de 4 mm. Nódulo de 3 mm en segmento lateral del lóbulo medio. Nódulo de 3 mm en segmento superior de la língula. No se observa derrame pleural. Corazón de tamaño normal. Aumento de tamaño del lóbulo tiroideo derecho asociado a calcificación gruesa y pequeños nódulos.

IMPRESIÓN DIAGNÓSTICA:
Nódulos pulmonares de naturaleza indeterminada. Nódulos pulmonares calcificados de naturaleza benigna. Ateromatosis calcica aortica y coronaria. Bocio multinodular.